Informe de TC de tórax

Descripción de hallazgos:
Tráquea y bronquios principales permeables. En el lóbulo medio y adyacente al hilio se identifica una masa pulmonar sólida con un halo en vidrio esmerilado que ha aumentado de tamaño respecto al examen anterior, actualmente mide 51 mm de diámetro mayor (medía 35 mm). Ésta masa determina estenosis del bronquio para el segmento lateral, sin amputarlo. Los otros nódulos pulmonares sólidos bilaterales igualmente han aumentado de tamaño respecto al estudio previo, a modo de ejemplo, el más grande de ellos en la base izquierda mide actualmente 30 mm, anteriormente medía 17 mm. Enfisema centrolobulillar aislado. Superficies pleurales y pericardio sin alteraciones. Corazón de tamaño normal. Grandes vasos mediastínicos de calibre y trayecto conservados. Ateromatosis calcificada aorto-coronaria. No se identifican linfonodos mediastínicos aumentados de tamaño. No se observa lesiones óseas infiltrativas ni destructivas.

Impresión:
Masa pulmonar derecha y nódulos pulmonares sólidos bilaterales de aspecto metastásico que muestran aumento de tamaño respecto al estudio previo.